Informe de TC de tórax

Hallazgos:
Opacidades en vidrio esmerilado y de relleno alveolar , comprometiendo fundamentalmente los lóbulos superiores. En los lóbulos inferiores se observan algunas densidades centrolobulillares y pequeños focos de condensación periféricos basales. También se observa algunas bandas atelectásicas. Derrame pleural laminar bilateral, discretamente mayor a izquierda. Adenopatías mediastínicas e hiliares bilaterales. Cámaras cardíacas de tamaño normal. No se observa derrame pericárdico.